Descripción de hallazgos: Vía aérea principal permeable. No se observa focos de condensación. Se ha resuelto el derrame pleural bilateral. Persisten algunas atelectasias subsegmentarias bibasales, mayores a izquierda. No se observa nódulos pulmonares sospechosos. Pequeño nódulo de 3 mm en el segmento anterior de lóbulo superior derecho (imagen 67). Grandes vasos mediastínicos de calibre conservado. Corazón de tamaño normal. Leve derrame pericárdico. Linfonodos mediastínicos de tamaño normal. Catéteres centrales bilaterales con extremos distales en vena cava superior. Esqueleto torácico sin lesiones infiltrativas. Discreto aumento de densidad del tejido adiposo subcutáneo de la pared torácica, sugerente de edema.
Impresión: Resolución del derrame pleural bilateral. Leve derrame pericárdico. Atelectasias bibasales.